Informe de TC de tórax

Hallazgos:
Tubo traqueal con extremo distal a nivel de la carina. Bronquios principales permeables. Condensación atelectásica de segmentos basales de ambos lóbulos inferiores mayor a derecha. Tenue opacidad reticular de predominio periférico en ambos campos, sin panal. No se demostró derrame pleural ni pericárdico. Corazón y vasos mediastino de calibre y trayecto conservados, no se demostró adenopatías mediastínicas. Tiroides aumentada de tamaño, heterogéneo. Vía venosa yugular derecha con extremo distal insinuado en aurícula derecha.

Impresión diagnóstica:
Condensación atelectásica bibasal. Alteración pulmonar intersticial, sin elementos de especificidad. Ateromatosis aórtica y coronaria. Bocio, signos sugerentes de tiroiditis.